TC de tórax
Descripción de hallazgos: Tráquea y bronquios fuentes permeables, de calibre normal. Bronquio para el segmento apical derecho con origen proximal en el bronquio fuente derecho, lóbulo medio hipoplásico y cisura mayor derecha incompleta. No se observa condensación, nódulos ni derrame pleural. Corazón de tamaño normal. Sin derrame pericárdico. Grandes vasos mediastínicos permeables y de calibre normal. Ateromatosis con pequeñas placas hipodensas en aorta descendente. No se observa linfonodos mediastínicos mayores de 10 mm. Esqueleto torácico sin lesiones destructivas. Acuñamiento del cuerpo vertebral de T6, sin cambios. Reservorio de quimioterapia la región pectoral derecha con extremo distal del catéter en vena cava superior. Pequeño nódulo hipodenso tiroideo derecho.
Impresión: Estudio sin evidencia de diseminación. Ateromatosis aórtica.